TC de tórax
Hallazgos: Árbol tráqueo bronquial principal permeable. Las bronquiectasias quísticas y el enfisema centrolobulillar del lóbulo superior izquierdo no presentan cambios. Los nódulos pulmonares no presentan cambios respecto al estudio previo. No se identifican las adenopatías supraclaviculares o paraaórtica derecha descritas en estudios previos. No se observan imágenes de condensación ni derrame pleural. Grandes vasos mediastínicos de trayecto normal. El tronco de la arteria pulmonar de calibre aumentado hasta 31 mm. sin cambios respecto a estudios previos. Esqueleto óseo sin lesiones destructivas. Persiste pequeña hernia hiatal. Corazón de tamaño normal. Catéter venoso con extremo en tronco braquiocefálico izquierdo.
Impresión diagnóstica: Estabilidad del tamaño y número de los nódulos pulmonares. Leve aumento de calibre del tronco de arteria pulmonar, sin cambios. Enfisema pulmonar y bronquiectasias quísticas del lóbulo superior izquierdo, sin cambios.